TC de tórax

Hallazgos:
Examen técnicamente adecuado, con buena opacificación de la arteria pulmonar y sus ramas. Defectos de llene en el árbol arterial pulmonar de la arteria pulmonar principal derecha e izquierda, con extensión a ramas segmentarias de todos los lóbulos pulmonares, compatibles con trombos, con opacidades en vidrio esmerilado en lóbulo superior derecho, asociado a engrosamiento septal, con la configuración de empedrado y condensaciones peribroncovasculares en lóbulo medio y lóbulos inferiores. Tronco de la arteria pulmonar de 24 mm de diámetro. Cámaras cardiacas de tamaño conservado, con relación VD/VI < 1. Grandes vasos mediastínicos sin alteraciones. Adenopatías cervicales a derecha de hasta 20 mm, y conglomerado de adenopatías paratraqueales superiores derechas que configuran una masa de hasta 57mm. El tronco venoso braquiocefálico izquierdo tiene un curso a través de dicha masa que disminuye su calibre. Derrame pleural bilateral, mayor a izquierda. Superficie pericardica sin alteraciones. Árbol traqueo-bronquial principal permeable. Esqueleto torácico sin lesiones traumáticas ni infiltrativas evidentes.

Impresión:
Tromboembolismo pulmonar bilateral de ramas principales y segmentario bilateral, sin signos de sobrecarga ventricular derecha. Areas parcheadas de engrosamiento de septos interlobulillares y opacidad en vidrio esmerilado, sugerente de edema. Masa mediastínica y adenopatía cervical que impresiona en el contexto de proceso linfoproliferativo. Derrame pleural bilateral mayor a izquierda. Se informa telefónicamente a Dr. [NOMBRE] (médico de turno en gastroenterología) a las 21:00 hrs hoy 26.10.2016.